TC de tórax

Descripción de hallazgos:
Árbol tráqueo-bronquial principal permeable. Pulmones sin imágenes de condensación. Nódulo de 5 mm en el segmento apical del lóbulo superior derecho (imagen 52, que en el estudio previo medía aproximadamente 3 mm). Pequeños nódulos subpleural en el segmento basal lateral del lóbulo inferior izquierdo de 3 mm (imagen 263) y de 2 mm en el segmento basal lateral del lóbulo inferior derecho (imagen 272). Superficies pleurales y pericardio sin alteraciones. Corazón de tamaño normal. Grandes vasos mediastínicos de trayecto y calibre normales. No se observa linfonodos aumentados de tamaño. Esqueleto torácico sin lesiones destructivas evidentes. Tornillo de osteosíntesis en la cabeza humeral derecha.

Impresión:
Pequeños nódulos pulmonares bilaterales de naturaleza indeterminada.